Hallazgos:
Tráquea y bronquios principales permeables, con pequeño traqueocele posterolateral derecho. Engrosamiento bronquial bilateral mayor hacia los lóbulos inferiores. Impactaciones mucosas periféricas en el lóbulo inferior izquierdo. Pequeños focos de condensación y atenuación en vidrio esmerilado bilaterales, en ambos lóbulos superiores y lóbulo inferior izquierdo. Opacidades centrolobulillares mas evidentes en lingula y lóbulo inferior izquierdo, algunas con morfología en "árbol en brote". Nódulos pulmonares sólidos en ambos lóbulos superiores, los de mayor tamaño en el segmento posterior del LSD, de 8 mm (Imagen 122) y apicoposterior del lóbulo superior izquierdo, de 7 mm (imagen 78). Extenso enfisema de predominio centrolobulillar. Atelectasias subsegmentarias bibasales y en língula. Pleura y pericardio sin alteraciones Corazón de tamaño normal. Tronco de la arteria pulmonar de calibre normal. Aorta de trayecto calibre normales. Ateromatosis aórtica y vasos supraaórticos. No se identifican linfonodos mediastínicos ni hiliares aumentados de tamaño. No se identifican lesiones óseas traumáticas ni de aspecto agresivo. Pequeña hernia hiatal por deslizamiento.

Impresión:
Pequeños focos de condensación bilaterales, de aspecto inflamatorio infeccioso. Nódulos pulmonares bilaterales, de aspecto indeterminado (probablemente inflamatorios). Moderado enfisema pulmonar. Ateromatosis aórtica